Tomografía computada de tórax
Hallazgos: Tráquea y bronquios principales permeables. En el parénquima pulmonar se observan incontables nódulos que miden entre 2 y 9 mm de diámetro, compatibles con implantes secundarios. No se observan focos de condensación. En la base del pulmón derecho se observa leve engrosamiento septal, hallazgo que pudiera estar relacionado con un compromiso linfangítico. Grandes vasos de calibre y configuración normal. Ateromatosis aórtica. Corazón de tamaño normal. No se observan linfonodos hiliares o mediastínicos aumentados de tamaño.
Impresión diagnóstica: Hallazgos compatibles con enfermedad pulmonar metastásica.